Informe de TC de tórax
Descripción de hallazgos: Vía aérea principal permeable con algunas secreciones en tráquea. Algunos tapones mucosos en bronquios segmentarios basales. Pulmones poco insuflados. Bandas parenquimatosas en lóbulos superiores y língula de aspecto secuelar. Areas de atenuación en vidrio esmerilado en las bases pulmonares posiblemente por hipoventilación. No se identifica derrame pleural ni neumotórax. Corazón de tamaño normal. Derrame pericárdico con densidad levemente > 20 UH de moderada a severa cuantía, podría corresponder a contenido hemático o proteináceo. Grandes vasos mediastínicos de trayecto y calibre normal, ateromátosis aórtica y de vasos supraaórticos. No se observan adenopatías mediastínicas. Pequeño trayecto fistuloso cervical anterior de antigua traqueostomía, sin colecciones. Fracturas antiguas de arcos costales anteriores sin cambios. Sonda de alimentación cursando través del esófago con extremo distal en antro gástrico. Catéter doble lumen subclavio izquierdo cuyo extremo distal no es posible precisar por artefacto de movimiento. Catéter subclavio derecho con extremo distal en atrio derecho. Clips metálicos en hilio hepático con aerobilia sin cambios.
Impresión: Derrame pericárdico de moderada a severa cuantía, con contenido hemático o proteináceo. Resto sin cambios.